Hallazgos: Examen técnicamente adecuado, con buena opacificación de la arteria pulmonar y sus ramas. No se observan defectos de llene en el árbol arterial pulmonar que sugieran trombos. Cámaras cardiacas aumentadas de tamaño, con relación VD/VI mayor a 1. Grandes vasos mediastínicos de calibre normal. Tronco de la arteria pulmonar de 24 mm de diámetro. Ateromatosis aortocoronaria y de algunas ramas viscerales. Árbol traqueo-bronquial principal permeable. Tráquea con morología en vaina de sable concordante con patología de base. Enfisema paraseptal y centrolobulillar, de predominio en lóbulos superiores y medio, con algunas bulas de lasta 16 mm. Engrosamiento de las paredes bronquiales con algunas bronquiectasias e impactaciones mucosas, estas últimas de predominio en lóbulos inferiores. Bandas apicales izquierdas, de aspecto cicatricial. Atelectasia completa del lóbulo inferior izquierdo con broncograma mucoso. No se observan imágenes de necrosis pulmonar. No se observan lesiones endobronquiales o nódulos sospechosos. No se observan linfonodos mediastínicos aumentados de tamaño. Superficies pleurales y pericardio sin alteraciones. Esqueleto torácico sin lesiones infiltrativas evidentes. Fracturas costales consolidadas. Espondilosis dorsal. Sonda enteral con extremo distal en estómago. Dos quistes renales izquierdo de 10 y 7 mm. Imagen quística de 28 mm en el espacio de morrison que impresiona corresponder a un quiste exofítico en el tercio inferior del riñón derecho. Esteatosis hepática.
Impresión diagnóstica: Examen sin evidencias de tromboembolismo pulmonar. Signos inflamatorios bronquiales. Atelectasia del lóbulo inferior izquierdo. Enfisema pulmonar moderado. Aumento de tamaño del VD.